HALLAZGOS: Tráquea y árbol bronquial principal permeable. Bula en segmento anterior del lóbulo superior izquierdo de 12 mm, sin cambios. No se observa derrame pleural ni pericárdico. Corazón de tamaño normal. Grandes vasos mediastínicos son de trayecto y calibre normal. Han aumentado de tamaño las adenopatías cervicales inferiores izquierdas, las que alcanzan hasta 14 mm. Linfonodos cervicales posteriores prominentes. No se observan adenopatías mediastínicas ni axilares. Reservorio de quimioterapia, con extremo distal de catéter en vena cava superior.
IMPRESIÓN DIAGNÓSTICA: Aumento de tamaño de las adenopatías cervicales inferiores izquierdas.